Hallazgos:
Tráquea y bronquios principales permeables, persisten engrosamientos parietales focales de distribución difusa, bilaterales, con áreas de estenosis, con calcificaciones endoluminales, en especial, en el bronquio del lóbulo inferior izquierdo. En la tráquea dicho engrosamiento respeta de la membrana traqueal posterior. Cambios post quirúrgicos de lobectomía superior derecha. Reexpansión del lóbulo medio. Dos pequeños nódulos subpleurales en el segmento superior del lóbulo inferior derecho de 3 mm de diámetro, uno cavitado sin cambios, y otro, que en estudio previo era de 2mm. Área de tenue vidrio esmerilado peribroncovascular en el lóbulo inferior derecho. No se observa derrame pleural. Superficie pleural y pericárdica sin alteraciones. Corazón de tamaño normal. No se observan adenopatías mediastínicas. Reservorio pectoral izquierdo, con extremo distal en vena cava superior. no se observan lesiones óseas.

Impresión diagnóstica:
Enfermedad difusa de la vía aérea compatible con traqueobroncopatía osteocondroplastica. Tenue vidrio esmerilado basal derecho que puede estar en contexto inflamatorio. Resto del examen sin cambios significativos.